TOMOGRAFÍA COMPUTADA DE TÓRAX

DESCRIPCIÓN DE HALLAZGOS:
Árbol tráqueo-bronquial principal permeable. Grandes vasos mediastínicos de trayecto y calibre normal. Pulmones bien insuflados, presentan un patrón difuso bilateral en vidrio esmerilado periférico asociado a un infiltrado reticular, bronquiolectasias por tracción y nodulos centrolobulillares. Hacia las bases se observa mosaico de perfusion. Múltiples nódulos sólidos bilaterales, los de mayor tamaño de 12 mm en el segmento anterior del LSD y en el segmento anterior del LSI de 6 mm. El resto varía entre 2 y 5 mm No se observa derrame pleural. Linfonodos mediastínicos levemente prominentes. Corazón de tamaño normal. Ateromatosis de boton aortico y arterias coronarias. La aorta ascendente mide 40 mm y la descendente 29 mm. El tronco de la arteria pulmonar principal mide 26 mm Angiomiolipoma renal izquierdo de 18 mm. El bazo no se observa. Nódulo de 39 mm en relación al fondo gátrico, contactando con el polo superior del riñón ¿bazo accesorio?

IMPRESIÓN:
Enfermedad pulmonar difusa con elementos de fibrosis, con patron no UIP. En los diagnosticos diferenciales considerar compromiso pulmonar secundaria a AR vs Neumonitis por hipersensibilidad. Nódulos pulmonares de naturaleza indeterminada Aterosclerosis aórtica y coronaria. Leve dilatación aórtica.